Informe de TC de tórax

Hallazgos:
Árbol traqueo bronquial principal permeable. No se observa focos de condensación ni nódulos pulmonares mayores a 4 mm. Superficie pleural sin alteraciones. Corazón de tamaño normal. No se observa derrame pericárdico. Grandes vasos mediastínicos de calibre y trayecto normales. No se observa linfonodos mediastínicos aumentados de tamaño. Esqueleto torácico sin lesiones traumáticas ni infiltrativas evidentes. Reservorio subcutáneo pectoral derecho con catéter con extremo distal en aurícula derecha, sin cambios. Anastomosis esófago-yeyunal permeable.

Impresión:
Examen sin evidencias de diseminación torácica.